Tomografía computada de tórax

Descripción de hallazgos:
Tráquea y bronquios principales permeables y de calibre normal. En el parénquima no se observan focos de condensación, ni signos de enfermedad intersticial. Granuloma calcificado de 4 mm en el lóbulo superior derecho. No se observan otras imágenes nodulares pulmonares. Grandes vasos de configuración y calibre normal. Ateromatosis aórtica. Corazón de tamaño conservado. No se observa aumento de tamaño de linfonodos hiliares ni mediastínicos.

Impresión:
Examen sin hallazgos significativos.